TC DE TÓRAX

HALLAZGOS:
Ambas venas yugulares internas, los troncos venosos braquiocefálicos y la vena cava superior se ven permeables. La vena subclavia derecha tienen buen calibre y es permeable. La vena subclavia izquierda solo se visualiza un su extremo más proximal, ausencia de representación de la subclavia izquierda en tercio medio y distal así como tampoco de la vena axilar izquierda, consistente con trombosis crónica no recanalizada. Se obtuvo buena opacificación de la arteria pulmonar y sus ramas. No se visualizan defectos de llene en arterias pulmonares hasta nivel segmentario compatible con trombos. Tronco arteria pulmonar mide 22 mm. Cámaras cardíacas de tamaño conservado, con relación VD/VI menor de 1. No se identifica derrame pericárdico. Grandes vasos mediastínicos sin alteraciones. Ateromatosis cálcica de la aorta. Aorta ascendente de 36 mm. de diámetro. Calcificación severa de la válvula aórtica, hipertrofia concéntrica del VI. No se visualizan adenopatías mediastínicas ni hiliares. No identifico derrame pleural ni neumotórax. Tráquea y bronquios principales permeables. No se observan focos de condensación ni nódulos pulmonares de aspecto sospechoso. Esqueleto torácico sin lesiones de aspecto infiltrativo. Dispositivo marcapasos en la región pectoral izquierda con electrodos en aurícula y región apical del VD.

IMPRESIÓN:
Trombosis crónica no recanalizada de la vena subclavia izquierda. Esclerosis cálcica avanzada de la válvula aórtica, hipertrofia concéntrica del VI. Examen sin evidencias de tromboembolismo pulmonar.